Tomografía computada de tórax
Hallazgos: Árbol tráqueo bronquial principal permeable. Pulmones sin imágenes de condensación ni nódulos mayores de 4 mm. Superficies pleurales y pericardio sin alteraciones. Grandes vasos mediastínicos sin alteraciones. No se observa linfonodos mediastínicos aumentados de tamaño. Linfonodo axilar izquierdo calcificado de 8 mm. Corazón de tamaño normal. Esqueleto torácico sin alteraciones. Pequeña hernia diafragmática posterior derecha con contenido adiposo.
Impresión diagnóstica: Examen sin evidencias de diseminación secundaria.